Hallazgos: Examen adquirido en espiración, con artefacto por movimiento respiratorio, mayor en las bases. Buena opacificación de la arteria pulmonar y ramas principales, pero escasa representación de las ramas periféricas. En estas condiciones, no se observa defectos de llene compatibles con trombos. Tronco de la arteria pulmonar de 31 mm de diámetro. Cámaras cardiacas de tamaño globalmente aumentado, con relación VD/VI < 1. Tenues focos hipodensos subendocardíacos en el VI, de aspecto secuelar isquémico. Leve derrame pericárdico. Aorta de calibre conservado. Placas de ateroma calcificadas coronarias y placas mixtas parietales en el aórticas, algunas de aspecto vulnerable en la aorta descendente y en arco, y placas ulceradas a nivel del tronco celiaco. Moderado derrame pleural izquierdo, con atelectasias parcial del lóbulo superior e inferior izquierdos. No se observa imágenes de condensación. Nódulo cisural izquierdo de 5 mm (imagen 94/277). No se observa linfonodos mediastínicos aumentados de tamaño. Árbol traqueo-bronquial principal permeable. Nódulos con densidad partes blandas de aproximadamente 36 mm en su eje mayor en el plano axial que comprometen el mediastino anterior, posiblemente de la cadena linfática mamaria interna izquierda, que determinan osteólisis del manubrio y segmento proximal del cuerpo esternal. Signos de mastectomía izquierda. Ascitis leve a moderada.
Impresión: Examen sin evidencias de tromboembolismo pulmonar. Moderado derrame pleural izquierdo. Nódulos de partes blandas del mediastino anterior con compromiso osteolítico esternal asociado, de aspecto neoplásico secundario. Ateromatosis aorto-coronaria, con placas de aspecto vulnerable en arco aórtico y aorta descendente. Cardiomegalia. Leve derrame pericárdico.